TC de tórax

Descripción de hallazgos:
Tráquea y bronquios permeables. Cambios cicatriciales apicales bilaterales con opacidades irregulares más evidente en el ápice del pulmón derecho con gruesas calcificaciones de su espesor, asociado a granulomas calcificados en ambos pulmones, el de mayor tamaño ubicado en el lóbulo inferior derecho de 9 mm de diámetro. Leve dilatación bronquial apical bilateral. No se observan focos de condensación. No se observa derrame pleural. Grandes vasos del mediastino de trayecto y calibre conservado. Linfonodos mediastínicos de tamaño normal, algunos de ellos calcificados paratraqueales y en el hilio derecho. Linfonodo cervical inferior izquierdo levemente aumentado de tamaño. Glándula tiroides disminuida de tamaño y con nódulos, el más evidente en el lóbulo izquierdo de 8 mm. Leve cantidad de líquido pericárdico. No se observan lesiones óseas.

Impresión diagnóstica:
Cambios cicatriciales apicales bilaterales, pequeñas bronquiectasias y granulomas calcificados, con mayor probabilidad en el contexto de secuelas de tuberculosis. Nódulos tiroideos.